Tomografía computada de tórax
Hallazgos: Árbol tráqueo-bronquial principal permeable. Pulmones bien insuflados, sin imágenes de condensación ni nódulos sospechosos. No se observa derrame pleural. A nivel de la unión del tercio proximal y tercio medio del esófago se observa un cuerpo extraño de morfología triangular y densidad ósea que mide 26 mm, asociado a aumento de atenuación del tejido adiposo adyacente y una pequeña burbuja de aire extraluminal. No se observan colecciones asociadas. No se observa linfonodos mediastínicos aumentados de tamaño. Grandes vasos mediastínicos de trayecto y calibre normal. Corazón de tamaño normal.
Impresión diagnóstica: Cuerpo extraño esofágico con signos de perforación. No se observan colecciones asociadas.